TC DE TÓRAX

HALLAZGOS:
Pulmones hipoinsuflados y con artefacto de movimiento respiratorio. Se ha retirado el tubo endotraqueal. Vía aérea central principal permeable. Han aparecido pequeños focos de condensación nodulares y periféricos que en el segmento apical del lóbulo superior derecho. Persiste el moderado derrame pleural derecho, con atelectasia parcial del lóbulo inferior. No se aprecian signos de loculación. Disminución significativa del derrame pleural izquierdo, actualmente laminar. Blandas atelectásicas basales izquierdas. Corazón de tamaño normal, sin derrame pericárdico. Ateromatosis coronaria y aórtica sin cambios. Tronco de la arteria pulmonar dilatado, mide 34 mm. No se han agregado adenopatías mediastínicas. Linfonodos retropectorales bilaterales, sin cambios. Vía venosa central yugular derecha con extremo distal insinuado en vena cava inferior, sin cambios. Vía venosa izquierda, con extremo distal en innominada. Sonda enteral avanzada al abdomen. Resto del estudio sin cambios significativos.

IMPRESIÓN:
Han aparecido focos nodulares de condensación apicales derechos. Controlar. Persiste el moderado derrame pleural derecho. Disminución del derrame pleural izquierdo, actualmente laminar. Dilatación del tronco de la arteria pulmonar.